TOMOGRAFÍA COMPUTADA DE TÓRAX
HALLAZGOS: Árbol tráqueo bronquial principal permeable. Pulmones adecuadamente insuflados, sin imágenes de condensación ni nódulos. Opacidad hipo ventilatoria basal posterior, que revierte al adquirir en prono. Pericardio y superficie pleural sin alteraciones. Corazón de tamaño normal. Grandes vasos mediastínicos de trayecto y calibre normales. No se observa linfonodos mediastínicos aumentados de tamaño. Placas marginales de ateroma calcificado en arco aórtico. Esqueleto torácico sin alteraciones evidentes.
IMPRESIÓN DIAGNÓSTICA: Ateromatosis aórtica.